Informe de TC de tórax

Hallazgos:
Tráquea y bronquios principales permeables. Imagen nodular parietal posterolateral derecha en la vía aérea superior de 8 mm que podrían corresponder a secreciones. Pulmones bien insuflados, sin imágenes de condensación. Nódulo subpleural (imagen 146) en segmento superior del lóbulo inferior izquierdo sin cambios significativos. No se observa nódulos sospechosos. Superficies pleurales y pericardio sin alteraciones. Corazón de tamaño normal con relación VD/VI < 1. Grandes vasos mediastínicos de calibre y trayecto normal. El tronco de la arteria pulmonar mide 21mm. En este estudio no angiográfico se identifica dilatación y defecto de llene central en rama de la arteria pulmonar para el segmento basal posterior del lóbulo inferior izquierdo compatible con trombo. No se observa linfonodos mediastínicos mayores de 10 mm. Esqueleto torácico sin lesiones traumáticas ni destructivas. Imagen hipodensa en lóbulo tiroideo izquierdo, mide de 25 mm en su eje mayor. Pequeña hernia hiatal.

Impresión:
Tromboembolismo pulmonar de aspecto reciente segmentario izquierdo sin signos de sobrecarga del ventrículo derecho. Nódulo tiroideo izquierdo. Pequeña hernia hiatal.